Tomografía computada de tórax

Hallazgos:
Árbol traqueo-bronquial principal permeable. Bronquiectasias cilindricas aisladas lingulares, asociado a opacidades en banda de aspecto residual. Atelectasias subsegmentarias de los segmentos basal posterior y lateral del lóbulo inferior izquierdo. Bandas atelectásicas subsegmentarias basales posteriores a derecha. Nódulo sólido subpleural de 3 mm en el segmento basal posterior del lóbulo inferior derecho. Nódulo subsólido de 4 mm en el segmento superior del lóbulo inferior derecho. Nódulo en el espesor de la cisura menor a derecha, posiblemente un linfonodo intracisural. Leve a moderado derrame pleural izquierdo. Corazón de tamaño normal. Mínimo derrame pericárdico. Grandes vasos mediastínicos de trayecto y calibre normales. Ateromatosis aórtica y de vasos supraaórticos. Adenopatías calcificadas subcarinal y en el hilio izquierdo. Esqueleto torácico sin lesiones traumáticas ni infiltrativas evidentes.

Impresión:
Leve a moderado derrame pleural izquierdo asociado a atelectasias subsegmentarias basales ipsilaterales. Bandas atelectásicas subsegmentarias basales derechas. Bronquiectasias cilindricas aisladas lingulares. Pequeños nódulos pulmonares derechos, de naturaleza indeterminada. Adenopatías calcificadas hiliar izquierda y mediastínica. Ateromatosis aórtica y de vasos supraaórticos.